TC de tórax
Descripción de hallazgos: Las medidas de la aorta son: Plano valvular 31 x 22 mm; Región sinusal 39 x 42 x 43 mm; Unión sinotubular 38 x 38 mm; Aorta ascendente 41 x 45 mm, arco transverso 27 x 29, istmo de 23 x 24 mm, Aorta descendente 24 x 24 mm. No se identifica flap de disección, hematomas ni áreas de estenosis. Tronco arterial pulmonar mide 28 mm. Orígenes de los troncos supraaórticos, tronco celíaco, arteria mesentérica superior, arterias renales y arterias coronarias permeables. Corazón de tamaño normal. No se observa derrame pericárdico. Leve aumento de grosor de las paredes del VI hasta 13 mm. La válvula aórtica morfológicamente tiene tres velos sin calcificaciones pero impresiona fusión parcial de los velos coronarios derecho e izquierdo. No se identifica linfonodos mediastínicos aumentados de tamaño. Vía aérea principal permeable. No se reconoce focos de condensación ni nódulos sospechosos. Imagen focal hipodensa en el cuerpo vertebral T2, sugerente de hemangioma. Esteatosis hepática. Imagen focal de aspecto quística de 5 mm en el segmento VII.
Impresión diagnóstica: Dilatación de raíz aórtica y de aorta ascendente. Leve hipertrofia ventricular izquierda. Posible válvula aórtica bicúspide funcional.